INFORME DE TC DE TÓRAX

DESCRIPCIÓN DE HALLAZGOS:
Examen limitado por artefacto de movimiento. Tras la administración de contraste endovenoso se logra adecuada opacificación del tronco de la arteria pulmonar y de sus ramas derecha e izquierda. No identifico defectos de llene endoluminales compatibles con trombos a este nivel siendo la evaluación limitada a distal. Corazón de tamaño conservado. La relación ventrículo derecho-izquierdo es menor a 1. La aorta torácica de calibre y trayecto normal, permeable. De similares características se observa sus principales supraaórticas . Tráquea y bronquios principales permeables. Focos de condensación con broncograma aereo en los segmentos posteriores de ambos lóbulos inferiores y a nivel de sus respectivos segmentos superiores. Leve derrame pleural a izquierda. No observo neumotórax. No identifico linfonodos patológicos mediastínicos. Sonda enteral con su extremo en fondo gástrico.

IMPRESIÓN:
Examen negativo para tromboembolismo pulmonar de ramas principales. Focos de condensación en ambos lóbulos inferiores con leve derrame pleural a izquierda.